TC de tórax

Hallazgos:
Árbol tráqueo-bronquial principal permeable. No se observa imágenes de condensación. Nódulos pulmonares de 3 mm en segmento apical y anterior del lóbulo superior derecho y nódulo de 2 mm en segmento lingular inferior. Mínimo enfisema pulmonar paraseptal en lóbulos superiores. Tenues opacidades reticulares en la periferia de los lóbulos inferiores, que impresionan de origen hipoventilatorio. Imágenes micronodulares en la periferia de los lóbulos superiores, que pudieran estar en relación con hábito tabáquico. Superficies pleurales sin alteraciones. Grandes vasos mediastínicos de calibre y trayecto habitual. Algunas placas de ateroma hipodensas en aorta descendente. Adecuada relación de cámaras cardiacas. No se observa derrame pericárdico. No se observan linfonodos mediastínicos aumentados de tamaño. Linfonodo hiliar derecho de 6 mm.

Impresión:
Pequeños nódulos pulmonares bilaterales de naturaleza indeterminada. Ateromatosis aórtica.